TC de tórax

Hallazgos:
Árbol traqueo-bronquial principal permeable. Pulmones sin imágenes de condensación ni nódulos. Superficies pleurales y pericardio sin alteraciones. Corazón de tamaño normal. Grandes vasos mediastínicos de trayecto y calibre normales. No se observa linfonodos mediastínicos aumentados de tamaño. Esqueleto torácico sin evidencia de lesiones destructivas. Alteración de la densidad ósea, especialmente en vértebras cervicodorsales y manubrio esternal, sin cambios

Impresión:
Examen sin evidencias de diseminación de primario conocido en el tórax.